HALLAZGOS: Árbol traqueo-bronquial principal permeable. Pulmones adecuadamente insuflados, sin imágenes de condensación. Dos nódulos pulmonares sólidos de 7 mm (imagen 199) y 5 mm (imagen 200) en el segmento basal lateral del lóbulo inferior izquierdo. Atelectasia subsegmentaria basal derecha. Bronquiectasias por tracción en ambos segmentos basales posteriores con leve engrosamiento septal en el mismo segmento pulmonar asociados a osteofitos dorsales prominentes. Superficies pleurales y pericardio sin alteraciones. Corazón de tamaño normal. Aorta torácica y tronco braquiocefálico elongadas, ateromatosis calcificada aortica y coronaria. Grandes vasos mediastínicos de calibre normal. No se observan linfonodos mediastínicos aumentados de tamaño. Espondilosis lumbar, resto del esqueleto torácico sin lesiones. Reservorio de quimioterapia en cuadrante superior torácico izquierda con extremo de catéter venoso central en vena cava superior.
IMPRESIÓN DIAGNÓSTICA: Pequeños nódulos pulmonares izquierdos inespecíficos. Ateromatosis calcificada aortica y coronaria. Espondilosis lumbar severa.